TC DE TÓRAX

HALLAZGOS:
Examen técnicamente adecuado, con buena opacificación de la arteria pulmonar y sus ramas. En la rama de la arteria pulmonar para el segmento basal posterior izquierdo se observa un defecto de llene compatible con trombo. Tronco de la arteria pulmonar de 36 mm de diámetro. Cámaras cardiacas de tamaño conservado, con relación VD/VI < 1. Restantes vasos mediastínicos sin alteraciones. No se observan linfonodos mediastínicos aumentados de tamaño. Superficies pleurales y pericardio sin alteraciones. Árbol traqueo-bronquial principal permeable. Pulmones parcialmente insuflados, sin imágenes de condensación. Persiste el ascenso del hemidiafragma derecho y las bandas atelectásicas bibasales, de predominio a derecha. Nódulos pulmonares bilaterales sin cambios significativos con respecto a examen previo. Resto del examen sin cambios

IMPRESIÓN:
Tromboembolismo pulmonar de la rama de la arteria pulmonar para el segmento basal posterior izquierdo sin signos de sobrecarga ventricular derecha, de aspecto reciente. Aumento del calibre de la arteria pulmonar. Nódulos pulmonares bilaterales sin cambios. Posible parálisis frénica derecha, sin cambios.